Tomografía computada de tórax

Hallazgos:
Examen técnicamente adecuado, con buena opacificación de la arteria pulmonar y sus ramas. No se observan defectos de llene en el árbol arterial pulmonar compatibles con trombos. Tronco de la arteria pulmonar de 29 mm de diámetro. Cámaras cardiacas de tamaño conservado, con relación VD/VI < 1. Grandes vasos mediastínicos de calibre y trayecto conservados. No se observan linfonodos mediastínicos aumentados de tamaño. Pericardio sin alteraciones. Leve derrame pleural bilateral, con atelectasia de ambos lóbulos inferiores y subsegmentarias en língula y lóbulo medio. Tubo traqueal bien posicionado. Ocupación del bronquio interlobar para lóbulo inferior derecho, posiblemente por contenido mucoso. Resto del árbol traqueo-bronquial principal permeable, con algunas secreciones en tráquea distal. Tubo traqueal bien posicionado. Pulmones sin imágenes de condensación ni nódulos sospechosos. Esqueleto torácico sin lesiones de aspecto agresivo. Sonda enteral cursando por esófago torácico, con extremo distal avanzado abdomen.

Impresión diagnóstica:
Examen sin evidencias de tromboembolismo pulmonar. Leve derrame pleural bilateral, con atelectasia de ambos lóbulos inferiores e imagen sugerente de tapón mucoso en bronquio interlobar para el lóbulo inferior derecho.